TC DE TÓRAX

DESCRIPCIÓN DE HALLAZGOS:
Árbol traqueo bronquial principal permeable. Persiste ocupación por material con densidad de partes blandas del vértice pulmonar derecho, asociada a reaccion perióstica costal adyacente, sin variación significativa respecto a estudio precedente. El nódulo del lóbulo superior izquierdo mide 19 mm, sin variación examen previo No se han agregado nuevos nódulos pulmonares. Enfisema pulmonar. Ateromatosis aórtica y de tronco supra aórtico con estenosis leve del origen de carótida común y vertebral izquierda. Corazón de tamaño normal. Derrame pericárdico leve sin variación a estudio previo. Reservorio para quimioterapia en pared torácica superior izquierda, extremo distal de catéter en vena cava superior. No se observa derrame pleural.

IMPRESIÓN DIAGNÓSTICA:
Control de neoplasia pulmonar, sin variacion significativa.